TOMOGRAFÍA COMPUTADA DE TÓRAX
HALLAZGOS: Árbol traqueo-bronquial principal permeable. No se observa imágenes de condensación. Pequeño nódulo pulmonar completamente calcificado, benigno en el segmento apicoposterior del lóbulo superior izquierdo (imagen 103). No han aparecido nódulos sospechosos. Superficies pleurales sin alteraciones. No se observa derrame pleural. Pericardio fino. Corazón de tamaño normal. Grandes vasos mediastínicos de trayecto y calibre conservados. No se observa linfonodos mediastínicos aumentados de tamaño. Esqueleto torácico sin lesiones traumáticas ni infiltrativas.
IMPRESIÓN: Control de cáncer operado, examen sin evidencias de diseminación torácica secundaria.